Tomografía computada de tórax

Hallazgos:
Marcapasos en región pectoral izquierda, con electrodos en ventrículo derecho, orejuela derecha y rama marginal del seno venoso coronario. Suturas metálicas de esternotomía sin defectos.. Clips de revascularización miocárdica. Electrodos epicárdicos. Árbol tráqueo-bronquial principal permeable. Pulmones bien insuflados, sin sombras de condensación. Nódulo de 3,7 en segmento apical del lobulo superior derecho. Nódulo de 2mm en segmento apicoposterior del lóbulo superior izquierdo Nódulos de 3 y 6mm en segmento basal lateral del lóbulo inferior izquierdo Grandes vasos mediastínicos de trayecto y calibre normal. Calcificaciones parietales aórticas. No se observa derrame pleural. No se observa linfonodos mediastínicos aumentados de tamaño. Corazón de tamaño normal.

Impresión diagnóstica:
Nódulos pulmonares de naturaleza indeterminada. Ateromatosis cálcica aortica.